Hallazgos: Árbol tráqueo-bronquial principal permeable. Pulmones bien insuflados, sin imágenes de condensación ni nódulos sospechosos. Pequeña opacidad triangular subpleural del LM, con aspecto de linfonodo, sin cambios. No se observa derrame pleural. Corazón de tamaño normal. Grandes vasos mediastínicos de trayecto y calibre normal. Tronco de arteria pulmonar mide 27 mm, aorta ascendente 33 mm. Aorta descendente 23 mm. No se observa linfonodos mediastínicos aumentados de tamaño.
Impresión diagnóstica: Examen sin cambios significativos con respecto a estudio previo. No se observan imagines sugerentes de diseminación toracica.